Informe de TC de tórax

Hallazgos:
Árbol traqueo-bronquial principal permeable. Patrón de atenuación en mosaico de perfusión de predominio en lóbulos superiores. Opacidades en vidrio esmerilado en los lóbulos inferiores, mayor a izquierda. Tres nódulos subpleurales bilaterales de hasta 4.5 mm. Nódulos pulmonares bilaterales, el mayor de 4.8 mm en el segmento apical del lóbulo superior derecho. Nódulos pericisurales bilaterales, el mayor de 10 mm en la cisura mayor derecha. Escaso enfisema centrolobulillar en los lóbulos superiores. Atelectasia subsegmentaria en el lóbulo inferior izquierdo. Ascenso hemdiafragma izquierdo. Pericardio sin alteraciones. Corazón de tamaño normal. Ateromatosis de las arterias coronarias. Grandes vasos mediastínicos de trayecto y calibre normales. Ateromatosis aortica y del origen de los troncos supra-aórticos. No se observan linfonodos mediastínicos aumentados de tamaño. Esqueleto torácico sin lesiones traumáticas ni infiltrativas evidentes. Cambios degenerativos en la columna dorsal.

Impresión:
Escaso enfisema centrolobulillar. Nódulos pulmonares y subpleurales bilaterales de naturaleza indeterminada. Patrón de atenuación en mosaico de perfusión que puede estar en contexto de enfermedad de la vía aérea pequeña, asociado a opacidades en vidrio esmerilado en los lóbulos inferiores, inespecíficas. Atelectasia subsegmentaria en lóbulo inferior izquierdo. Ateromatosis aórtica, coronaria y de los troncos supraórticos.